Tomografía computada de tórax

Descripción de hallazgos:
Árbol traqueo-bronquial principal permeable. Múltiples opacidades en vidrio esmerilado predominantemente periféricas, con algunos focos de condensación y bandas parenquimatosas, mayor en lóbulos inferiores. No se observa derrame pleural. Corazón aumentado de tamaño a expensas de los ventrículos. Marcapasos en región pectoral izquierda con extremo distal del electrodo en VD. Placas de ateroma calcificadas en arterias coronarias. Electrodos epipericárdicos. Grandes vasos mediastínicos de calibre conservados. Múltiples placas de ateroma calcificadas en aorta y vasos supraaórticos. No se observan linfonodos mediastínicos ni axilares aumentados de tamaño. En el esqueleto torácico no se observan lesiones óseas destructivas. Alambres de esternotomía continuos.

Impresión diagnóstica:
Neumopatía multifocal, con hallazgos altamente sospechosos de neumonía COVID 19. Cardiomegalia. Ateromatosis aórtica, vasos supraaórticos y coronarias.